Informe de TC de tórax

Hallazgos:
Árbol traqueo-bronquial principal permeable. Pequeño traqueocele posterolateral derecho, sin significado patológico. No se observan imágenes de condensación No se observan nódulos pulmonares mayores de 4 mm. Superficies pleurales y pericardio sin alteraciones. Corazón de tamaño normal. Grandes vasos mediastínicos de trayecto y calibre normales. No se observan linfonodos mediastínicos aumentados de tamaño. Esqueleto torácico sin lesiones.

Impresión diagnóstica:
Sin hallazgos de significado patológico.